Tomografía computada de tórax

Hallazgos:
Árbol traqueo-bronquial principal permeable, escasas imágenes de impactación mucosa bronquial. nódulo en vidrio esmerilado de 5 mm en lóbulo inferior izquierdo (imagen 169 serie 6). Escasas opacidades lineales periféricas del lóbulo inferior derecho, inespecíficas. Atelectasias subsegmentarias en el segmento anterior del lóbulo derecho y segmento inferior de la língula. Superficies pleural y pericárdica sin alteraciones. Vasos mediastínicos de calibre trayecto normales. Placas ateromatosas calcificadas en la aorta y arterias coronarias. Placas de superficie irregular en la aorta descendente torácica. Corazón de tamaño normal. No se observan adenopatías mediastínicas. Espondilosis dorsal. No se observan lesiones óseas infiltrativas. IMPREISIÓN: Nódulo pulmonar de naturaleza indeterminada. Ateromatosis cálcica aorto-coronaria. Placas de alto riesgo en la aorta descendente.